Informe de TC de tórax

Hallazgos:
Adecuada opacificación de la arteria pulmonar y sus ramas. No se observan defectos de llene en el árbol arterial pulmonar compatibles con trombos. Corazón de tamaño aumentado. Relación VD/VI menor a 1. Grandes vasos mediastínicos de calibre y trayecto conservado. Placas ateromatosas calcificadas de la pared aórtica, vasos supra aórticos y arteria coronaria izquierda. Tronco de la arteria pulmonar mide 29 mm de diámetro. No se observan linfonodos mediastínicos aumentados de tamaño. Pequeños linfonodos retrocrurales. Árbol traqueo bronquial principal permeable, con algunas opacidades lineales intraluminales, compatibles con secreciones. No se observan imágenes de condensación ni nódulos. Tenue enfisema paraseptal y centro lobulillar, principalmente en lóbulos superiores. Patrón retricular en las bases, probablemente debido a hipoinsuflación. Atelectasias bibasales subsegmentarias. Pequeña hernia hiatal con ascenso del fondo gástrico y hernia de Bochdalek izquierda de contenido adiposo. Irregularidad cortical de arcos costales posteriores superiores bilaterales, que pueden estar en contexto de fracturas antiguas. Aplastamiento del cuerpo vertebral de T6 y menor magnitud de T12. Pequeña lesión hipodensa del cuerpo vertebral de L2 de 18 mm, con aspecto de hemangioma.

Impresión diagnóstica:
Examen sin evidencias de tromboembolismo pulmonar. No se observa evidencia de diseminación torácica de primario conocido. Enfisema pulmonar. Leve cardiomegalia. Pequeña hernia hiatal y hernia de Bochdalek. Fractura por aplastamiento de T6 y parcial de T12.